Hallazgos:
Árbol traqueo bronquial principal permeable, de calibre conservado. No se observan focos de condensación ni nódulos sospechosos. Bandas atelectásicas subsegmentarias en el lóbulo inferior izquierdo de aspecto cicatricial, sin cambios. No se observa derrame pleural. Grandes vasos mediastínicos y corazón sin cambios. No se observan adenopatías hiliares ni mediastínicas. Adyacente al esófago se visualiza un ganglio de 10 mm, también sin variaciones. Catéter de quimioterapia subcutáneo pectoral izquierdo, con extremo distal en tronco braquiocefálico. Pequeño trombo adyacente al catéter de quimioterapia en el tronco braquiocefálico izquierdo. No se identifican lesiones óseas en este estudio.

Impresión:
Examen sin hallazgos sugerentes de diseminación secundaria intratorácica. Trombosis parcial en la vena braquiocefálica izquierda.